TC DE TÓRAX
HALLAZGOS: Examen técnicamente limitado por artefacto de movimiento. Se logra suficiente contraste a nivel de arteria pulmonar y ramas segmentarias. Defectos de llene de las ramas arteriales pulmonares para el segmento basal lateral del lóbulo inferior derecho. Arteria pulmonar a nivel de la bifurcación de calibre normal mide 22 mm de diámetro. Cámaras cardiacas de tamaño normal, sin desviación de septo y con relación VD/VI menor a 1. Aorta de trayecto y calibre conservado. No se identifican signos categóricos de disección ni hematoma mural. Árbol tráqueo-bronquial principal permeable. Condensación periférica en la unión de los segmentos basales posterior y lateral del lóbulo inferior derecho. No se identifican módulos pulmonares mayores de 4 mm. No se observa derrame pleural. No se observa linfonodos mediastínicos aumentados de tamaño. Linifonodo hiliar derecho aumentado de tamaño, mide 8 mm en el eje menor,
IMPRESIÓN: Signos de tromboembolismo pulmonar derecho sin evidencia de sobrecarga del ventrículo derecho. El foco de condensación del lóbulo inferior derecho puede corresponder a un infarto o a un foco de hemorragia pulmonar.